Antecedentes clínicos: Mediastinitis, colección paraesofágica, gastrectomía vertical con colección drenada, estudio de nuevas colecciones.
Descripción de hallazgos: Vía aérea principal permeable, con secreciones en el bronquio fuente izquierdo. Tubo traqueal a 26 mm de la carina. Atelectasia parcial de los lóbulos inferiores. No se observa nódulos sospechosos. Leve derrame pleural bilateral. Dos tubos pleurales a derecha con extremos distales en la región basal del espacio pleural y en la cisura mayor. Mínimo neumotórax derecho. Grandes vasos mediastínicos permeables y de calibre conservado. Catéter yugular derecho con extremo en atrio derecho. Imágenes de gas en la región paraesofágica inferior derecha, de 6 x 51 x 12 mm, sin delimitarse colecciones líquidas. Sonda enteral avanzada a abdomen. Moderado enfisema de partes blandas de la pared toracoabdominal mayor a derecha. Esqueleto torácico sin lesiones infiltrativas.
Impresión diagnóstica: Neumomediastino leve. Leve derrame pleural bilateral. Mínimo neumotórax derecho.